Informe de TC de tórax
Hallazgos: Artefacto de movimiento. Aorta torácica elongada, de calibre normal, mide aproximadamente 38 mm en su porción ascendente y 28 mm en la descendente. No se observa imágenes parietales espontáneamente hiperdensas. Persiste disección de aorta descendente, desde un segmento algo más distal que en examen previo, a nivel del hiato diafragmático. No se observa variaciones significativas de sus diámetros. Troncos supraaórticos permeables, de calibre normal y elongados. Tronco celíaco, arteria mesentérica superior y arteria renal izquierda nacen del lumen verdadero, permeables y de calibre conservado en sus porciones proximales. La arteria renal derecha nace del lumen falso. Leve aumento de tamaño del ventrículo derecho y aurícula izquierda. Calcificación de arterias coronarias. No hay derrame pericárdico. Tronco de la arteria pulmonar de calibre normal. No se observa trombos en las ramas arterias pulmonares centrales. Linfonodos mediastínicos de tamaño normal. Linfonodo hiliar derecho de 8 mm. Vía aérea central permeable. Tenues opacidades en vidrio esmerilado periféricas en língula y lóbulos inferiores, inespecíficas. Opacidad plana de aspecto nodular de 7 mm en el plano cisural derecho y 3 nódulos pulmonares izquierdos de hasta 4 mm, sin cambios. Bronquiectasias cilíndricas del lóbulo medio, asociado a signos de disminución de volumen. No se observa derrame pleural ni neumotórax.
Impresión: Disección aórtica tipo B, con compromiso principalmente de aorta abdominal, con leve menor extensión craneal del falso y sin cambios significativos de calibre respecto a control anterior. No se observa nuevas lesiones aórticas. Leve dilatación de ventrículo derecho y aurícula izquierda. Ateromatosis cálcica aórtica y de arterias coronarias. Bronquiectasias cilíndricas y atelectasia parcial del lóbulo medio.